INFORME DE TC DE TÓRAX
HALLAZGOS: Árbol traqueo-bronquial principal permeable. No se observa imágenes de condensación ni nódulos. Leve derrame pleural izquierdo asociado a atelectasia pasiva del parénquima pulmonar adyacente. Corazón de tamaño normal. No se observa derrame pericárdico. Grandes vasos mediastínicos de calibre y trayecto conservado. No se observa linfonodos mediastínicos aumentados de tamaño. Esqueleto torácico sin lesiones traumáticas ni infiltrativas.
IMPRESIÓN: Leve derrame pleural izquierdo .